Informe de TC de tórax
Descripción de hallazgos: Árbol traqueo-bronquial principal permeable. Cambios cicatriciales postquirúrgicos apicales sin cambios significativos. Los nódulos pulmonares bilaterales han aumentado levemente de tamaño, con modo ejemplo, la masa pulmonar basal derecha que en el estudio previo medía 35 mm actualmente mide 37 mm y la masa de la periferia de la língula que anteriormente medía 31 mm actualmente mide 33 mm. Se ha resuelto el foco de bronquiolitis infecciosa basal derecho. No se observa derrame pleural. Corazón de tamaño normal. Pericardio sin alteraciones. Grandes vasos mediastínicos de calibre y trayecto conservados. No se identifica linfonodos mediastínicos aumentados de tamaño. Pequeños linfonodos paracardíacos derechos, sin variaciones. No se identifica lesiones óseas infiltrativas ni destructivas. Reservorio de quimioterapia en región pectoral izquierda con catéter con extremo distal en aurícula derecha.
Impresión: Aumento de tamaño de las metástasis pulmonares. Resolución de foco de bronquiolitis infecciosa basal derecho.